Informe de TC de tórax
Hallazgos: Vía aérea central permeable. Bronquio cardiaco. Densidades reticulares, bronquiolectasias por tracción y opacidades en vidrio esmerilado bilaterales, subpleurales y con cierto predominio en lóbulos inferiores de discreta mayor extensión respecto a examen anterior. Opacidad focal en vidrio esmerilado en el segmento basal posterior del LII, no presente en el estudio previo. Escaso enfisema pulmonar sin cambios. Cambios post biopsia en relación a la cisura menor, con elementos de sutura. Superficie pleural y pericárdica sin alteraciones. Corazón de tamaño normal. Tronco pulmonar prominente, mide 34 mm. Resto de los grandes vasos mediastínicos de calibre y trayecto normales. No se observan linfonodos mediastínicos ni hiliares mayores a 10 mm. Esqueleto torácico sin lesiones destructivas.
Impresión: Enfermedad pulmonar difusa fibrosa, de leve mayor extensión respecto a examen previo. Opacidad focal en vidrio esmerilado en el LII, posiblemente de origen inflamatorio, controlar. Resto del examen sin otros cambios significativos para consignar.